TOMOGRAFÍA COMPUTADA DE TÓRAX
HALLAZGOS: Examen técnicamente adecuado, con buena opacificación de la arteria pulmonar y sus ramas. No se observa defectos de llene en el árbol arterial pulmonar compatibles con trombos. Tronco de la arteria pulmonar de 25 mm de diámetro. Corazón de tamaño normal, sin dilatación ventricular derecha. Escasas placas de ateroma parietales aórticas. Àrbol tráqueo bronquial principal permeable. En los segmentos posterior y apical del lóbulo superior derecho se observa una condensación masiforme mal delimitada, rodeada de vidrio esmerilado, que determina disminución de calibre de las estructuras broncovasculares subsegmentarias. Superficies pleurales y pericardio sin alteraciones. No se observa linfonodos mediastínicos aumentados de tamaño. Esqueleto torácico sin lesiones destructivas evidentes.
IMPRESIÓN: Examen sin evidencias de tromboembolismo pulmonar. Foco de condensación del lóbulo superior derecho, que puede ser de origen infeccioso o neoplásico. Indispensable controlar.